Informe de TC de tórax
Hallazgos: Vía aérea principal permeable. No se observa focos de condensación ni nódulos pulmonares. Ha aparecido una banda parenquimatosa de aspecto atelectásico en el segmento anterior del lóbulo superior derecho. No se identifica derrame pleural. Grandes vasos mediastínicos de calibre conservado. Corazón de tamaño normal, no se observa derrame pericárdico. No se identifica adenopatías. Nódulos hipodensos tiroideos bilaterales. Reservorio en región pectoral derecha, con extremo distal de catéter en vena subclavia derecha. No se observa lesiones óseas infiltrativas. Aumento de densidad del tejido adiposo de la región axilar derecha, de aspecto inflamatorio.
Impresión: Sin evidencia de diseminación secundaria. Ateromatosis coronaria. Nódulos tiroideos.